Tomografía computada de tórax
Hallazgos: Árbol tráqueo-bronquial principal permeable. Grandes vasos mediastínicos de trayecto y calibre normal. Placas parietales calcificadas en la aorta descendente. Pulmones bien insuflados, sin imágenes de condensación. Nódulo cisural alargado en el lóbulo inferior derecho, de 5 mm (imagen 144) cuyo aspecto es sugerente de un linfonodo intrapulmonar, y no presenta cambios respecto a estudio precedente. Moderado derrame pleural derecho, de mayor cuantía que en el estudio previo, observando una imagen sugerente de nódulos pleurales de pequeño tamaño. No se observa linfonodos mediastínicos aumentados de tamaño. Corazón de tamaño normal. Hernia hiatal por deslizamiento, que contiene aumento, el cual presenta contornos nodulares concordantes con carcinomatosis. Nódulo tiroideo izquierdo.
Impresión: Leve derrame pleural derecho, de mayor cuantía que en el estudio previo, y con pequeñas imágenes nodulares que sugieren implantes pleurales. Nódulo cisural derecho estable. Hernia hiatal de contenido omental con signos de carcinomatosis. Ateromatosis aortica. Nódulo tiroideo izquierdo.